DESCRIPCIÓN DE HALLAZGOS: Árbol traqueo-bronquial principal permeable. Leve enfisema paraseptal en lóbulos superiores. Opacidades nodulares periféricas y subpleurales bilaterales, la mayor de ellas en el segmento superior del LID, sin cambios. No se observan nódulos sospechosos. Tenue patrón en mosaico en lóbulos inferiores, con signos de atrapamiento en cortes en espiración. Superficies pleurales y pericardio sin alteraciones. Corazón de tamaño normal. Grandes vasos mediastínicos de trayecto y calibre normales. Ateromatosis aórtica y coronaria. No se observan linfonodos mediastínicos aumentados de tamaño. Esqueleto torácico sin lesiones traumáticas ni infiltrativas evidentes. Quiste renal exofítico derecho de 28 mm.
IMPRESIÓN DIAGNÓSTICA: Leve enfisema pulmonar. Signos sugerentes de enfermedad de la vía aérea pequeña. Nódulos pulmonares bilaterales, sin cambios respecto a estudio previo. Ateromatosis aórtica y coronaria.